HALLAZGOS:
Árbol tráqueo-bronquial principal permeable. No se observa imágenes de condensación. Nódulos pulmonares sólidos ubicados en el segmento lateral lóbulo medio, mide 5 mm (Imagen 235), en el segmento basal anterior y basal lateral del lóbulo inferior derecho, miden 3 mm y 4 mm (Imagen 241 y 227), y segmento basal posterior del lóbulo inferior izquierdo, mide 3 mm (imagen 259), no han variado significativamente su tamaño. No han aparecido nuevos nódulos. La bula subpleural derecha ha aumentado su tamaño hasta 5 cm (antes medía 2 cm), y está asociada a bandas de aspecto cicatricial. Superficies pleurales y pericardio sin alteraciones. Grandes vasos mediastínicos de calibre y trayecto conservado. Ateromatosis cálcica de vasos coronarios y aorta. No se observa linfonodos mediastínicos ni axilares aumentados de tamaño. Esqueleto torácico sin lesiones óseas traumáticas ni infiltrativas evidentes. Pequeño nódulo tiroideo izquierdo hipodenso, sin cambios.

IMPRESIÓN:
Nódulos pulmonares, sin cambios significativos respecto a estudios previos.